TOMOGRAFÍA COMPUTADA DE TÓRAX

HALLAZGOS:
Vía aérea central permeable. No se observa focos de condensación ni nódulos sospechosos. Tampoco se identifica derrame pleural ni pericárdico. Corazón de tamaño normal. Aorta elongada con leve dilatación de la aorta ascendente, mide 41 mm. El resto de los grandes vasos mediastínicos de calibre habitual. Placas de ateroma parcialmente calcificadas de el arco aórtico y no calcificadas en aorta descendente. Pequeñas adenopatías hiliares derechas , de 8 mm, estables. Nódulo sólido denso prevascular a nivel de la vena innominada, de 8 x 10 mm, también sin cambios, inespecífico. Tiroides de tamaño conservado, con nódulo hipodenso de 6 mm en el lóbulo tiroideo izquierdo. Pequeña hernia hiatal. Cambios degenerativos multisegmentarios dorsal y cervical baja, sin lesiones destructivas.

IMPRESIÓN:
Ateromatosis aórtica. Leve dilatación de aorta ascendente. Nódulo tiroideo izquierdo. Pequeña hernia hiatal.